Hallazgos:
Árbol traqueo-bronquial principal permeable. Tubo traqueal con extremod distal en bronquio fuente derecho. Atelectasia completa del pulmón izquierdo. Atelectasia del segmento superior del lóbulo inferior derecho y otras subsegmentarias en el lóbulo superior y en los segmentos basales del lóbulo inferior ipsilateral. No se observan imágenes de condensación ni nódulos sospechosos. Superficies pleurales y pericardio sin alteraciones. Corazón de tamaño normal. Grandes vasos mediastínicos de trayecto y calibre normales. Leve ateromatosis cálcica aórtica. No se observan linfonodos mediastínicos aumentados de tamaño. Esqueleto torácico sin lesiones traumáticas ni infiltrativas evidentes.

Impresión:
Intubación monobronquial derecha asociado a atelectasia completa del pulmón izquierdo. Atelectasia segmentaria superior del lóbulo inferior derecho y otras subsegmentarias basales y del lóbulo superior ipsilateral. Ateromatosis aórtica.